TC DE TÓRAX
DESCRIPCIÓN DE HALLAZGOS: Árbol tráqueo-bronquial principal permeable. Grandes vasos mediastínicos de trayecto y calibre normal. El tronco de la arteria pulmonar mide 22mm. La aorta ascendente mide 32 mm y la aorta descendente mide 24 mm. Pulmones bien insuflados, sin imágenes de condensación. Nódulo pulmonar de 3 mm en el segmento anterior del LSI. Dos nódulos de 3 mm en el LII. No se observa derrame pleural. No se observa linfonodos mediastínicos aumentados de tamaño. Corazón de tamaño normal.
IMPRESIÓN DIAGNÓSTICA: Pequeños nódulos pulmonares izquierdos, de naturaleza indeterminada.